Informe de TC de tórax

Hallazgos:
Árbol tráqueo bronquial principal permeable, con leve engrosamiento difuso de sus paredes. No se evidencias condensaciones pulmonares. Se observa un pequeño Granuloma calcificado de 3 mm en el segmento superior del lóbulo inferior izquierdo, también pequeños linfonodos calcificados en el hilio adyacente al mismo segmento, sin significado patológico actual. No se evidencia derrame pleural ni neumotórax. Grandes vasos mediastínicos de calibre y trayecto conservado. Se evidencian algunas placas de ateroma calcificado a nivel aórtico y en arterias coronarias. Corazón de tamaño conservado. En forma incidental se evidencia una imagen nodular en el lóbulo tiroideo izquierdo de 14 mm de diámetro. No se evidencian adenopatías mediastínicas.

Impresión:
Leve engrosamiento bronquial difuso, de aspecto inespecífico. Nódulo tiroideo izquierdo de aspecto indeterminado. Ateromatosis cálcica aórtica y de arterias coronarias.